TC de tórax
Descripción de hallazgos: Árbol traqueo-bronquial principal permeable. Persiste el leve engrosamiento difuso de las paredes bronquiales. No se observa imágenes de condensación. Bandas parenquimatosas cicatriciales en lóbulo medio y lóbulo inferior izquierdo. Los cuatro nódulos sólidos en los segmento basal lateral y basal anteromedial del lóbulo inferior izquierdo miden hasta 6 mm (imágenes 215, 223 y 224) sin cambios. Otro nódulo de 3 mm en el segmento anterior del lóbulo superior derecho (imagen 155), calcificado, benigno. Persiste el patrón de atenuación en mosaico pulmonar bilateral. Imágenes aisladas de enfisema paraseptal. Superficie pleural y pericardio sin alteraciones. Se identifica un defecto de llene central en el trayecto de la vena braquiocefálica izquierda, que se extiende hasta el origen de la vena cava superior. El cayado de la vena azigos se encuentra prominente. Escasa representación de las venas yugulares internas. Restantes vasos del mediastino permeables y de calibre normal. Placas de ateroma calcificadas parietales aórticas. Reservorio de quimioterapia en hemitórax anterior izquierdo, con extremo distal de catéter insinuado en vena cava superior. Corazón de tamaño levemente aumentado, por leve crecimiento de las cámaras izquierdas. Calcificaciones del anillo mitral y el plano valvular aórtico, Ateromatosis calcificada aortica y de vasos coronarios. No se observa linfonodos mediastínicos aumentados de tamaño. Esqueleto torácico sin lesiones traumáticas ni infiltrativas evidentes.
Impresión: Trombosis venosa de la vena braquiocefálica izquierda y uno de la vena cava superior en relación al trayecto del catéter de quimioterapia, de aspecto reciente. Nódulos pulmonares del lóbulo inferior izquierdo, sin cambios. Signos sugerentes de bronquiolitis constrictiva. Cardiomegalia leve. Ateromatosis aortica y de vasos coronarios.